Tomografía computada de tórax

Descripción de hallazgos:
Árbol tráqueo-bronquial principal permeable. Persiste patrón reticular basal bilateral simétrico de la misma cuantía que en examen previo. Grandes vasos mediastínicos de trayecto y calibre normal. Pulmones bien insuflados, sin sombras de condensación ni nódulos. Quiste pulmonar de 6 mm en segmento basal anterior del lóbulo inferior derecho Linfonodos mediastínicos paratraqueales superiores e inferiores bilaterales y subcarinales siendo el mayor de ellos de 9mm no existiendo un cambio significativo con examen previo. Adenopatías axilares derechas que demuestran crecimiento frente a examen previo, el mayor de ellos de 2 cm. No se observa derrame pleural. Corazón de tamaño normal.

Impresión diagnóstica:
Crecimiento de adenopatías axilares derechas. Resto de examen sin cambios significativos.